Tomografía computada de tórax
Hallazgos: Vía aérea principal permeable. En este control el nódulo pericisural derecho descrito en examen previo impresiona corresponder a pequeña estructura vascular. Nódulos pulmonares izquierdos de hasta 4 mm, sin cambios. No se observa imágenes de condensación. Persiste atelectasia parcial del segmento medial del lóbulo medio y subsegmentaria basal izquierda. No se observa derrame pleural. Corazón de tamaño normal. Aorta y arteria pulmonar de calibre normal. No se aprecia adenopatías mediastínicas ni hiliares. Esqueleto torácico sin lesiones infiltrativas.
Impresión: Pequeños nódulos pulmonares, estables en número y tamaño.